Informe de TC de tórax

Descripción de hallazgos:
Tráquea y bronquios permeables, de calibre normal. No se observan focos de condensación ni nódulos pulmonares. Superficies pleurales normales. Grandes vasos de configuración y calibre conservado. Corazón de tamaño normal. Linfonodos mediastínicos sin alteraciones. Incidentalmente, se observa disminución significativa de la densidad hepática.

Impresión:
Tomografía computada de tórax sin hallazgos significativos. Esteatosis hepática.